TC de tórax

Hallazgos:
Tráquea y bronquios principales permeables, con algunas secreciones en la tráquea. Engrosamiento septal micronodular bilateral difuso, asociado a engrosamiento del intersticio axial, que determina disminución de calibre de los bronquios segmentarios de los lóbulos inferiores y a nódulos y masas peribroncovasculares en los lóbulos inferiores, mayor a derecha. Nódulo lingular de 13 mm (imagen 165). Grandes vasos mediastínicos de calibre y trayecto conservados. Corazón de tamaño normal. Adenopatías cervicales inferiores derechas, en el espacio prevascular, retrocrurales, subcarinales, paratraqueales superior derecha e inferiores bilaterales, paracardíaca derecha e hiliares bilaterales. Leve derrame pleural izquierdo. No se observa derrame pericárdico. Lesiones osteolíticas en manubrio esternal y cuerpos vertebrales T5 y T9. Reservorio de quimioterapia en región pectoral derecha, con catéter con extremo distal en vena cava superior. Catéter yugular izquierdo con extremo distal también en vena cava superior. Pequeña hernia hiatal por deslizamiento.

Impresión:
Hallazgos compatibles con linfangitis carcinomatosa bilateral, con mayor compromiso de los lóbulos inferiores. Lesiones osteolíticas esternales y en cuerpos vertebrales dorsales, de aspecto secundario. Adenopatías cervicales inferiores derechas, hiliares y mediastínicas bilaterales. Leve derrame pleural izquierdo. Nódulo pulmonar lingular de naturaleza indeterminada.